Informe de TC de tórax
Descripción de hallazgos: Árbol traqueo-bronquial principal permeable. No se observan imágenes de condensación. Nódulo de 5 mm en el segmento lateral del lóbulo medio, de morfología poligonal, probablemente linfonodo intrapulmonar. Nódulos sólidos de 4 mm subpleural en el segmento basal lateral del lóbulo inferior derecho (imagen 241), de 5 mm en el segmento basal lateral del lóbulo inferior izquierdo (238, 267) y subpleural en el segmento basal anteromedial del lóbulo inferior izquierdo (252) y de 3 mm en segmento anterior del lóbulo superior izquierdo (133) y basal lateral del lóbulo inferior izquierdo (236). Superficies pleurales sin alteraciones. No se observa derrame pleural Corazón de tamaño normal. No se identifica derrame pericárdico. Grandes vasos mediastínicos de trayecto y calibre normales. No se observan linfonodos mediastínicos ni hiliares aumentados de tamaño. Esqueleto torácico sin lesiones de aspecto agresivo.
Impresión diagnóstica: Pequeños nódulos pulmonares bilaterales de naturaleza indeterminada.